TC DE TÓRAX

HALLAZGOS:
Tráquea y bronquios principales permeables. Pulmones de volumen normal, con moderado enfisema en los lóbulos superiores, asociado a engrosamiento intersticial de tipo reticular en la periferia de los lóbulos inferiores donde se agrega opacidad en vidrio esmerilado. Nódulo subpleural de 4 mm. en lóbulo inferior izquierdo (imagen 113). Corazón y vasos mediastínicos de calibre normal. Aorta torácica tortuosa. Pericardio de espesor conservado. No observo adenopatías mediastínicas. No se demostró lesiones óseas destructivas. Imagen esclerótica en el cuarto arco costal izquierdo, posiblemente un foco de enostosis.

IMPRESIÓN:
Pequeño nódulo pulmonar de aspecto indeterminado, posiblemente un linfonodo, se sugiere controlar. Enfisema asociado a bronquiolitis respiratorio con fibrosis, entidades vinculadas al hábito tabáquico.